TC DE TÓRAX

DESCRIPCIÓN DE HALLAZGOS:
Vía aérea principal permeable. No se observan focos de condensación ni nódulos. No se observa derrame pleural. Grandes vasos mediastínicos de calibre conservado, con algunas placas de ateroma mixtas en aorta y tronco supraaórticos. Vena innominada sin defectos de llene en su interior, desarrollo de circulación colateral, probablemente secudaria a trombosis antigua (descrita en tomografía previa). Corazón de tamaño conservado. Calcificaciones en arterias coronarias. Linfonodos mediastínicos de tamaño normal. Signos de esófago entero anastomosis. Hernia hiatal. Cambios postquirúrgicos de gastrectomía. Clips quirúrgicos en lecho vesicular. .

IMPRESIÓN:
Examen sin evidencia de diseminación intratorácica de enfermedad. Ateromatosis cálcica aórtica, de troncos supraaórticos y de arterias coronarias.